Hallazgos:
Se logra adecuada opacificación de la arteria pulmonar y de sus ramas principales, no identificando defectos de llene sugerentes de tromboembolismo pulmonar. Corazón de tamaño normal, con adecuada relación del VD/ VI. Pericardio fino, sin derrame. Tronco de la arteria pulmonar de calibre normal, mide 27 mm. Árbol traqueobronquial principal permeable. Al comparar con estudio previo, se observa resolución de las imágenes de condensación del lóbulo superior izquierdo y língula, así como del pequeño foco en vidrio esmerilado en segmento apical del LSD. También se ha resuelto la imagen nodular pulmonar izquierda Sólo persisten algunas bandas atelectásicas subsegmentarias en base pulmonar izquierda. No se observan nódulos pulmonares sospechosos ni derrame pleural. Grandes vasos mediastínicos de calibre conservado No se observan adenopatías mediastínicas. Linfonodo periesofágico de 6 mm, inespecífico, de menor tamaño.

Impresión:
Estudio sin evidencia de tromboembolismo pulmonar. Resolución de las imágenes de condensación y nódulos pulmonares. Se ha resuelto el derrame pleural.